Tomografía computada de tórax
Descripción de hallazgos: Adecuada opacificación de la arteria pulmonar y sus ramas tras la administración de medio de contraste. No se identifica defectos de llenado endoluminales. El tronco de la arteria pulmonar mide 25 mm de diámetro. Corazón de tamaño conservado. No se identifica derrame pericárdico. Calcificación de arterias coronarias. No se identifica linfonodos mediastínicos mayores de 10 mm de diámetro. Aorta ascendente aumentada de calibre, midiendo hasta 43 mm de diámetro. La aorta descendente también se encuentra aumentada de calibre, midiendo hasta 35 mm y presentando múltiples placas de ateroma calcificadas en su pared desde el cayado aórtico y hacia distal, no identificándose complicaciones subyacentes. No se observa focos de condensación en el parénquima pulmonar así como tampoco derrame pleural. Bandas atelectásicas subsegmentarias y aumento de la densidad en ambas bases pulmonares, posiblemente por hipoventilacion. Quiste aislado de 15 mm de diámetro en el segmento posterior del lóbulo inferior derecho. Adyacente a éste, se identifica una calcificación de 7 mm de diámetro, inespecífica.
Impresión diagnóstica: Examen negativo para síndrome aórtica aguda. Ectasia de la aorta ascendente y descendente asociada a enfermedad ateromatosa aórtica de carácter moderado a severo. Quiste pulmonar en el lóbulo inferior derecho.